TC DE TÓRAX
HALLAZGOS: Traquea y bronquios principales permeables y de calibre normal. Pequeño nódulo pulmonar en el segmento ápico posterior del lóbulo superior izquierdo, no mayor de 2 mm., sin cambios al comparar con estudio anterior. No han aparecido nuevos nódulos. Bandas lineales de aspecto hipoventilatorio basal bilateral. No se observan focos de condensación. En el mediastino superior se observa una adenopatía inmediatamente anterior a la traquea y distal a la glándula tiroides de 13 mm. Adenopatía paratraqueal izquierda y periesofágicas, estas últimas con tendencia a formar conglomerados, el mayor de ellos de 2,5 cm. Ateromatosis aórtica. Corazón de tamaño normal. En la pared antero superior del tórax han aparecido dos nódulos subcutáneos, el mayor de 14 mm. Glándulas suprarrenales normales.
IMPRESIÓN DIAGNÓSTICA: Aparición de adenopatías en la región superior del mediastino en ubicación periesofágica y paratraqueal. Nódulos cutáneos en la pared anterior del tórax.